TC DE TÓRAX

HALLAZGOS:
En la cavidad residual del hemitórax izquierdo se observa una lesión quística de 7,7 cm de diámetro, de contornos bien delimitado y con algunas calcificaciones en su pared. Hacia medial y extendiéndose en el mediastino se observa otra lesión quística que hace cuerpo con la previamente descrita, que mide 5 x 4 cm, contactando la arteria pulmonar derecha y la tráquea, esta última desplazada y comprimida a derecha. Adyacente a la lesión quística de mayor tamaño se observan al menos dos imágenes quísticas, una de ellas alargada, de 17 mm de grosor y que contacta con la pared del VI y otra hacia inferior contactando la superficie diafragmática de 3,9 cm en su eje mayor. El mediastino desplazado a izquierda. Aorta y arteria pulmonar de calibre conservado. Corazón de tamaño normal. Pericardio visible sin alteraciones. Ascenso del hemidiafragma izquierdo en forma secundaria. Tráquea de leve menor calibre en el tercio medio por compresión del quiste descrita, no presenta signos de infiltración. Pulmón derecho de aspecto tomográfico normal, sin focos de condensación, nódulos o lesiones quísticas. No se observa derrame pleural derecho. Suturas metálicas esternales. No se identifican lesiones focales hepáticas.

IMPRESIÓN DIAGNÓSTICA:
Neumonectomía izquierda. Lesiones quísticas en la cavidad residual izquierda y el mediastino compatible con recidiva de quiste hidatídico.